Descripción de hallazgos:
Adecuada permeabilidad de la tráquea y los bronquios principales, sin observar imágenes endoluminales. Los pulmones se presentan poco insuflados, existiendo imágenes de atelectasias subsegmentarias en ambas bases. Granuloma calcificado de 3 mm. en lóbulo inferior izquierdo . No observo áreas de condensación, ni signos de compromiso pulmonar intersticial. En el mediastino no se demuestra adenopatías, y los grandes vasos son de calibre normal. Corazón de tamaño normal. No hay alteraciones pericárdicas.

Impresión:
Finas atelectasias bibasales.